Tomografía computada de tórax

Hallazgos:
Tráquea y bronquios principales permeables. No se observa focos de condensación. Los pequeños nódulos pulmonares sólidos que se controlan no muestran cambios significativos de tamaño respecto a examen previo. No han aparecido nuevos nódulos. Superficies pleurales y pericárdicas sin alteraciones. Grandes vasos mediastínicos de tamaño y calibre normales. Escasas placas de ateroma parietales en aorta descendente. Corazón de tamaño normal. No se observan linfonodos mediastínicos aumentados de tamaño. Cambios postquirúrgicos en esófago distal.

Impresión:
Pequeños nódulos pulmonares de carácter indeterminado, sin cambios significativos respecto a examen previo.